INFORME DE TC DE TÓRAX

DESCRIPCIÓN DE HALLAZGOS:
Árbol traqueo-bronquial principal permeable. Pulmones adecuadamente insuflados, sin imágenes de condensación ni nódulos sospechosos. Superficies pleurales y pericardio sin alteraciones. Corazón de tamaño normal. Calcificaciones en arterias coronarias. Grandes vasos mediastínicos de trayecto y calibre normales. Placas de ateroma parietales aórticas parcialmente calcificadas. No se observan linfonodos mediastínicos aumentados de tamaño. Esqueleto torácico sin lesiones traumáticas ni destructivas. Tiroides aumentada de tamaño, con nódulos bilaterales. Cuerpo extraño de densidad metálica de 4 mm en las partes blandas de la pared torácica lateral izquierda.

IMPRESIÓN:
Bocio nodular. Ateromatosis aortocoronaria.